TC de tórax
Hallazgos: Árbol traqueobronquial principal permeable. Se observa una alteración pulmonar difusa caracterizada por retículo intralobulillar de predominio periférico asociado a bronquielectasias por tracción. Algunas áreas mal delimitadas de aumento de la densidad en vidrio esmerilado. No hay panalización. No se observan imágenes de condensación ni nódulos sospechosos. No se observa derrame pleural. Corazón de tamaño normal, metaplasia adiposa localizada miocardio en pared anterior. Calcificaciones coronarias y valvular aórtica. Mínima cantidad de líquido pericárdico. Dilatación aneurismática de la aorta ascendente hasta 41 mm. Ateromatosis cálcica aórtica y de vasos supra aórticos. Aumento de calibre del tronco de la arteria pulmonar hasta 31 mm. No se observan linfonodos mediastínicos aumentados de tamaño. Quiste hepático de 32 mm en el lóbulo izquierdo. Adelgazamiento cortical renal izquierdo asociado a leve hidronefrosis. Esqueleto torácico sin lesiones traumáticas ni destructivas. IMRESION TOMOGRÁFICA: Enfermedad pulmonar difusa con elementos de fibrosis, sin características típicas de UIP, podría corresponder a NSIP. Ateromatosis cálcica aorto-coronaria, posible secuela de infarto en pared anterior del VI. Aumento de calibre de la arteria pulmonar y dilatación aneurismática de la aorta ascendente.